Hallazgos:
Tráquea y bronquios principales permeables. Importante alteración de la arquitectura pulmonar caracterizada por disminución de volumen de los lóbulos superiores, especialmente el izquierdo, que se encuentra con una atelectasia cicatricial completa, existiendo hiperinsuflación del lóbulo inferior izquierdo. El parénquima pulmonar aireado presenta densidad marcadamente inhomogénea, con áreas parchadas de menor atenuación y menor densidad vascular que, en adquisición en espiración, demuestran atrapamiento aéreo. No se demuestran masas pulmonares. Algunas bronquiectasias por tracción en los segmentos atelectásicos mencionados hacia los lóbulos superiores. No observo masas o adenopatías mediastínicas. La aorta torácica y arteria pulmonar son de calibre normal. Corazón de tamaño conservado. No hay derrame pleural ni derrame pericárdico. Calcificaciones parenquimatosas pulmonares en lóbulo inferior izquierdo y ambos lóbulos superiores Ganglio calcificado en hilio pulmonar izquierdo y subcarinal. No observo lesiones óseas.

Impresión:
Acentuados cambios cicatriciales de los lóbulos superiores, asociado a calcificaciones parenquimatosas pulmonares y mediastínicas, concordante con enfermedad granulomatosa antigua, posiblemente tuberculosis. No se demostró masas o adenopatías mediastínicas.